Tomografía computada de tórax

Hallazgos:
Examen técnicamente adecuado, con buena opacificación de la arteria pulmonar y sus ramas. No se observan defectos de llene en el árbol arterial pulmonar compatibles con trombos. Tronco de la arteria pulmonar aumentado de tamaño, mide 35 mm de diámetro. Corazón aumentado de tamaño, con gran dilatación de las aurículas y con relación cavidades derechas/cavidades izquierdas mayor a 1. El resto los grandes vasos mediastínicos de calibre conservado, con placas de ateroma aórticos y en arterias coronarias calcificadas. Cambios de cirugía de revascularización miocárdica izquierda. No se observan adenopatías mediastínicas. Superficies pleurales y pericardio sin alteraciones. Árbol traqueo-bronquial principal permeable. Secreciones traqueales. Pulmones poco insuflados, sin imágenes de condensación ni nódulos sospechosos. Enfisema paraseptal bilateral leve. Opacidades parenquimatosas parcheadas en vidrio esmerilado, constituyendo un patrón en mosaico, asociado a leve engrosamiento septal interlobulillar liso bilateral con predominio en los lóbulos inferiores, este último, posiblemente congestivo. Cambios degenerativos dorsales. Alambres de esternotomía se observan continuos. Hígado de contornos nodulares, con aumento relativo del lóbulo caudado, compatible con signos de daño hepático crónico. Hernia hiatal. Electrodo epicárdico.

Impresión diagnóstica:
Examen sin evidencias de tromboembolismo pulmonar. Signos de hipertensión pulmonar. Cardiomegalia. Enfisema pulmonar leve. Ateromatosis cálcica aórtica y en las arterias coronarias.